Tomografía computada de tórax

Hallazgos:
Vía aérea principal permeable. Persiste nódulo sólido con broncograma aéreo en el segmento apical del lóbulo superior derecho, de 15 mm en su eje mayor, estable desde 2016. No se observa focos de condensación. Persisten pequeñas opacidades pleuropulmonares periféricas en los segmentos posterior y apical del lóbulo superior derecho, sin cambios. Han aparecido algunos nódulos pulmonares de bordes mal definidos en los lóbulos inferiores, lóbulo medio y língula, los mayores de hasta 4 mm en el segmento superior del lóbulo inferior derecho, la mayoría de distribución centrolobulillar y algunos en las superficies pleurales derechas. No se observa derrame pleural. Superficie pleural lisa. Grandes vasos mediastínicos permeables y de calibre normal. Calcificaciones parietales aórticas. Corazón de tamaño normal, no se observa derrame pericárdico. No se identifica adenopatías mediastínicas o hiliares según criterio de tamaño. No se observa lesiones óseas destructivas o traumáticas.

Impresión diagnóstica:
Estabilidad de la opacidad pulmonar focal apical derecha. Aparición de pequeños nódulos pulmonares bilaterales, que pueden estar en contexto de fenómenos inflamatorios de la vía aérea pequeña. Ateromatosis aórtica.